Hallazgos: Árbol tráqueo-bronquial principal permeable. Grandes vasos mediastínicos de trayecto y calibre normal. Corazón de tamaño normal. No se identifican focos de condensación. Nódulo de 5 mm en el segmento superior del LID. Nódulo periférico de 3 mm en el segmento anterior del LSD. Quiste aislado de 13 mm en el segmento basal medial del LID. Finas bandas subpleurales bibasales, probablemente en el contexto de fenómenos de hipoventilación. No se observa derrame pleural ni neumotórax. No se observa linfonodos mediastínicos aumentados de tamaño con este método de estudio no contrastado.
Impresión: Nódulos pulmonares de aspecto indeterminado, se sugiere controlar con tomografía computada en 6 a 12 meses.